Tomografía computada de tórax
Descripción de hallazgos: Tubo orotraqueal, con extremo distal insinuado en bronquio fuente derecho. Árbol traqueo-bronquial principal permeable. Condensación - Atelectasias bibasales. Opacidades con atenuación en vidrio esmerilado parcheadas de predominio en ambos ápices pulmonares asociado a discreto engrosamiento septal liso, predominantemente apical. No se identifica nódulos sospechosos. Derrame pleural laminar bilateral. Corazón aumentado de tamaño. Pericardio sin alteraciones. Tronco arteria pulmonar levemente dilatado, mide 29 mm de diámetro. El resto de los grandes vasos mediastínicos de trayecto y calibre normales. Catéter venoso yugular derecho, con extremo distal en vena cava superior. No se observan linfonodos mediastínicos aumentados de tamaño. Esqueleto torácico sin lesiones traumáticas ni infiltrativas evidentes.
Impresión diagnóstica: Intubación monobronquial derecha. Condensación-atelectasias bibasales asociado a derrame pleural laminar. Opacidades parcheadas en vidrio esmerilado asociado a discreto engrosamiento septal liso, sugerente de edema pulmonar. Cardiomegalia. Leve dilatación del tronco arteria pulmonar.